TC de tórax

Hallazgos:
Árbol traqueo bronquial principal permeable. Nódulo periférico de 3.4 mm de diámetro en el segmento basal posterior del lóbulo inferior izquierdo. Nódulo de 4,6 mm de diámetro en el segmento superior del lóbulo inferior derecho. Nódulo periférico de 4.8 mm de diámetro en el segmento basal lateral del lóbulo inferior derecho. Pequeño engrosamiento plano de aspecto benigno en el plano de la cisura horizontal. Las estructuras vasculares mediastínicas no presentan alteraciones. No se observa linfonodos mediastínicos aumentados de tamaño. Cámaras cardiacas de tamaño normal. No se observa derrame pleural.

Impresión:
Pequeños nódulos pulmonares de naturaleza indeterminada.